Informe de TC de tórax
Hallazgos: Árbol traqueo-bronquial principal permeable. No se observa focos de condensación ni nódulos pulmonares de carácter sospechoso. Bandas parenquimatosas retractiles en los lóbulos superiores y , en menor medida, en segmentos superior del lóbulo inferior derecho y medial del lóbulo medio, asociadas a nódulos calcificados, algunas bronquiectasias cilíndricas e impactaciones mucosas. No se observa derrame pleural ni neumotórax. Superficie pericárdica sin alteraciones. Corazón de tamaño normal. Grandes vasos mediastínicos de calibre y trayecto normales, con placas de ateromas calcificadas en el arco aórtico y en origen de los vasos supraaórticos. No se observa linfonodos mediastínicos aumentados de tamaño. Linfonodos hiliares derechos calcificados. Glándula tiroides heterogénea, con pequeñas calcificaciones. Esqueleto torácico sin lesiones traumáticas ni infiltrativas evidentes.
Impresión: Cambios de aspecto secuelar granulomatoso pulmonares bilaterales. Ateromatosis aórtica. Pequeños nódulos tiroideos.